TC de tórax
Descripción de hallazgos: Árbol traqueo-bronquial principal permeable. Pequeños nódulos pulmonares de aspecto calcificados. Pequeñas bulas aisladas bilaterales, probablemente manifestación de leve enfisema. No se observan imágenes de condensación. Superficies pleurales y pericardio sin alteraciones. Corazón de tamaño normal. Grandes vasos mediastínicos de trayecto y calibre normales. No se observan linfonodos mediastínicos aumentados de tamaño. Linfonodo hiliar derecho aumentado de tamaño hasta 10 mm. Masa pancreática de aproximadamente 40 mm, con dilatación proximal del conducto pancreático principal. Esqueleto torácico sin lesiones traumáticas ni infiltrativas evidentes.
Impresión diagnóstica: Nódulos pulmonares calcificados de aspecto residual. Linfonodo hiliar derecho aumentado de tamaño, inespecífico. Masa pancreática concordante con antecedentes.